TOMOGRAFÍA COMPUTADA DE TÓRAX

HALLAZGOS:
Se observa numerosos nódulos pulmonares de distribución al azar y de distintos tamaño, algunos de ellos con cavitación central. El mayor mide aproximadamente 3,4 cm. Una de estas lesiones rodea parcialmente el bronquio del segmento superior del lobulo inferior izquierdo. El árbol traqueo bronquial principal se observa permeable. No se observa linfonodos mediastínicos aumentados de tamaño. Cámaras cardiaca de tamaño normal. No se observa derrame pleural. Hernia hiatal. En el lóbulo tiroideo derecho se observa un nódulo hipodenso de aproximadamente 2 cm de diámetro.

IMPRESIÓN:
Nódulos pulmonares bilaterales compatibles con metástasis. Nódulo tiroideo derecho.